TC de tórax

Antecedentes clínicos de tabaquismo activo. Hallazgos. Tráquea y bronquios de calibre normal, permeables. Leve engrosamiento difuso de las paredes bronquiales. No se identifica lesiones nodulares pulmonares sospechosas ni áreas de condensación. Quiste aéreo subpleural de 13 mm. Discreto enfisema paraseptal en lóbulos superiores. Nódulo calcificado apicoposterior de lóbulo superior izquierdo, benigno. No hay evidencia de derrame pleural. Corazón de tamaño normal. Calcificaciones en arterias coronarias. Arteria pulmonar de calibre conservado. Aorta de calibre y trayecto normales, con placas de ateroma calcificadas en la pared. Calcificación en origen de arteria subclavia izquierda. No se identifican adenopatías. Hernia hiatal, con ascenso de fondo y parte de cuerpo gástrico al tórax. No se identifica lesiones óseas destructivas. Fractura con acuñamiento anterior del cuerpo vertebral de T12.

Impresión:
Leve enfisema paraseptal. Hernia hiatal. Ateromatosis aortocoronaria. Fractura flexocompresiva del cuerpo vertebral de T12.